Tomografía computada de tórax
Hallazgos: Traqueo-bronquial principal permeable. Engrosamiento bronquial difuso. No se observan imágenes de condensación. No se identifican nódulos pulmonares mayores de 3 mm. Banda atelectásica subsegmentaria en el segmento basal posterior del lóbulo inferior izquierdo asociado a bronquioloectasias por tracción, de aspecto residual. Fina banda atelectásica basal derecha. Pericardio sin alteraciones. No se observa derrame pleural. Mínimo enfisema centroacinar bilateral. Grandes vasos mediastínicos de calibre y trayecto normales. Algunas placas ateromatosas calcificadas en arco, aorta descendente y origen de arteria subclavia izquierda. Catéter venoso yugular derecho con extremo distal en vena cava superior. Corazón de tamaño normal. Extensas calcificaciones coronarias en CD y DA. No se observan linfonodos mediastínicos aumentados de tamaño. Esqueleto torácico sin lesiones infiltrativas evidentes. Pequeña hernia hiatal por deslizamiento.
Impresión: Mínimo enfisema pulmonar. Enfermedad ateromatosa coronaria. Leve ateromatosis aórtica y de vasos supraaórticos. Hernia hiatal.